TC de tórax
Descripción de hallazgos: Árbol traqueo bronquial permeable. Enfisema de predominio paraseptal en lóbulo superior y segmentos superiores de los lóbulos inferiores. Atelectasia segmentaria pasiva basal derecha. Opacidad apical derecha, con algunas calcificaciones en su espesor, de aspecto residual. Leve neumotórax y derrame pleural laminar derechos. Tubo de drenaje pleural ingresando por el cuarto espacio intercostal anterior derecho, con extremo distal en el espacio pleural del aspecto anterior del LSD. Pericardio sin alteraciones. Grandes vasos mediastínicos de calibre y trayecto normales. No se observan linfonodos mediastínicos aumentados de tamaño. Corazón de tamaño normal. Nódulo tiroideo derecho de 5 mm. Esqueleto torácico sin lesiones traumáticas ni destructivas. Enfisema de las partes blandas y de pared torácica anterior derecha. Linfonodo gastrohepático de 11 mm.
Impresión: Leve hidroneumotórax derecho con tubo de drenaje pleural bien situados. Enfisema pulmonar. Pequeño nódulo tiroideo derecho.